TC DE TÓRAX
DESCRIPCIÓN DE HALLAZGOS: Árbol traqueo-bronquial principal permeable. Pulmones adecuadamente insuflados, sin imágenes de condensación. Nódulos sólidos de 5 mm en el segmento medial del lóbulo medio (imagen 154 y 171), sin cambios. Nódulos sólidos de hasta 4 mm en el segmento apical del lóbulo superior derecho (imagen 77, 81 y 94), sin cambios. Nódulo de 2 mm en la língula (144), sin cambios. Nódulo de 4 mm en el segmento basal lateral del LII (imagen 241), sin cambios. No han aparecido nuevos nódulos pulmonares. Leve enfisema pulmonar, sin cambios. Superficies pleurales y pericardio sin alteraciones. Grandes vasos mediastínicos de trayecto y calibre normales. Corazón de tamaño normal. No se observa linfonodos mediastínicos aumentados de tamaño. Esqueleto torácico sin lesiones infiltrativas. Cambios degenerativos de la columna vertebral dorsal. Nódulo tiroideo derecho, hipodenso, de 12 mm, de mayor tamaño. Calcificación en plano glandular de la mama es derecha. Diminución de calibre de la vena yugular izquierda y de la unión yugulo subclavia, similar a estudio previo.
IMPRESIÓN: Pequeños nódulos pulmonares de naturaleza indeterminada, estables. Leve enfisema pulmonar. Signos sugerentes de trombosis crónica de la unión yugulo subclavia izquierda. Nódulo tiroideo derecho, de mayor tamaño con respecto a estudio previo.